TC de tórax

Hallazgos:
Se logra adecuado contraste a nivel de arteria pulmonar y ramas segmentarias. Defectos de llene de la arteria pulmonar derecha que se extiende por la rama para el lóbulo superior y sus ramas segmentarias, y por la arteria interlobar, además en las ramas segmentarias para los segmentos basal posterior del lóbulo inferior derecho, anterior del lóbulo superior izquierdo, basal lateral y posterior del lóbulo inferior izquierdo. Arteria pulmonar a nivel de la bifurcación de calibre normal, con diámetro de 27 mm. Cámaras cardiacas de tamaño normal, sin desviación de septo y con relación VD/VI menor a 1. No se observa derrame pericárdico. Grandes vasos mediastínicos de trayecto y calibre normal. Calcificaciones parietales aórticas. Árbol tráqueo-bronquial principal permeable. Pulmones bien insuflados, sin imágenes de condensación ni nódulos. Derrame pleural bilateral de leve cuantía. No se observa linfonodos mediastínicos aumentados de tamaño. Edema en el plano celular subcutáneo.

Impresión:
Tromboembolismo pulmonar bilateral. Derrame pleural bilateral leve. Ateromatosis aórtica.